Informe de TC de tórax
Hallazgos: Árbol tráqueo-bronquial principal permeable. Extensos focos de condensación bilaterales, parcheado, de predominio periférico y posterior, con algunas áreas de vidrio esmerilado, bandas parenquimatosas subpleurales y engrosamiento septal interlobulillar. No se observan nódulos sospechosos. Superficies pleurales y pericardio sin alteraciones. No se observa derrame pleural. Corazón de tamaño normal. Leve dilatación del tronco de la arteria pulmonar, mide 31 mm a nivel de la bifurcación. El resto del grandes vasos mediastínicos presentan trayecto y calibre normales. leve ateromatosis del arco aórtico. Adenopatía subcarinal de 10 mm. No se observan lesiones traumáticas ni destructivas en el esqueleto torácico.
Impresión: Hallazgos altamente sugerentes de neumonía multifocal por COVID-19. Leve dilatación del tronco arteria pulmonar que puede traducir hipertensión pulmonar. Adenopatía subcarinal, inespecífica.